Hallazgos:
El nódulo en vidrio esmerilado del lóbulo superior izquierdo no ha variado de tamaño, mide 7 mm. No han aparecido otros nódulos. No se observan focos de condensación. Superficies pleurales normales. Grandes vasos de trayecto y calibre normal. Corazón de tamaño normal. Pericardio sin alteraciones. Linfonodos hiliares, mediastínicos y parietales normales.

Impresión:
Nódulo pulmonar en el lóbulo superior izquierdo de naturaleza indeterminada, sin cambios al comparar con estudio anterior.